TOMOGRAFÍA COMPUTADA DE TÓRAX
DESCRIPCIÓN DE HALLAZGOS: Árbol traqueo-bronquial principal permeable, con escasas secreciones en su tercio medio. Engrosamiento bronquial, con algunas bronquiectasias y bronquiolectasias por tracción bilaterales, de predominio en lóbulos superiores e inferiores. El parénquima pulmonar muestra áreas de vidrio esmerilado parchado bilateral, asociado a engrosamiento de septos interlobulillares e imágenes de retículo intralobulillar de leve predominio en lóbulos superiores y segmento apical del LID. Existen también pequeñas imágenes quísticas peribroncovasculares en el lóbulo medio. No se observa panalización. En adquisición espirativa no se evidencia atrapamiento aéreo significativo. Banda atelectásica del segmento lingular inferior. Nódulos sólidos de hasta 5 mm, los más evidentes en el LSD (im 46 y 48). No se observan focos de condensación. Leve enfisema paraseptal en lóbulos superiores. Superficies pleurales y pericardio sin alteraciones. Corazón de tamaño normal. Grandes vasos mediastínicos de trayecto y calibre normales. El tronco de la arteria pulmonar mide 30 mm. No se observan adenopatías mediastínicas. Fractura reciente del 6, 7º y 8° arco costal izquierdos, con algunos signos de consolidación. Nódulos tiroideos bilaterales, de hasta 9 mm a izquierda. Quiste renal derecho de 12 mm.
IMPRESIÓN: Enfisema paraseptal. Enfermedad pulmonar intersticial con escasos elementos de fibrosis. Posiblemente corresponde a una enfermedad intersticial relacionada al tabaco. Pequeños nódulos de naturaleza indeterminada. Fracturas costales izquierdas.